TOMOGRAFÍA COMPUTADA DE TÓRAX

HALLAZGOS:
Pulmones adecuadamente insuflados. No se observa focos de condensación. En relación al segmento basal lateral del lóbulo inferior derecho se observa una imagen calcificada de 18 mm de diámetro mayor (imagen 107), en el lumen de un bronquiolo terminal. No se observa nódulos pulmonares sospechosos. No se observa adenopatías mediastínicas. Linfonodos hiliares derechos y paratraqueal superior derecho calcificados. No se observa derrame pleural ni pericárdico. Corazón de tamaño normal. Calcificaciones coronarias. Grandes vasos mediastínicos permeables, algunas calcificaciones parietales aórticas. Disminución del calibre de la vena yugular derecha, ¿trombosis antigua?. No se observa lesiones óseas traumáticas ni destructivas. Espondilosis dorsal.

IMPRESIÓN DIAGNÓSTICA:
Hallazgos compatibles con broncocele calcificado en lóbulo inferior derecho. Ateromatosis aórtica y coronaria.